Informe de TC de tórax
Descripción de hallazgos: Vía aérea central permeable. Nódulo en vidrio esmerilado de 5 mm en el segmento posterior del lóbulo superior derecho (imagen 107), inespecífico. No se identifica imágenes de condensación. No se reconoce derrame pleural. Grandes vasos mediastínicos de calibre y trayecto conservados. Ateromatosis calcificada aórtica. Corazón de tamaño aumentado por dilatación del VI. Ateromatosis calcificada de vasos coronarios. No se identifica derrame pericárdico. No se reconoce adenopatías. Esqueleto sin lesiones infiltrativas. Pequeño nódulo subcutáneo superficial en la región pectoral anterior izquierda de 9 mm, inespecífico. En los segmentos visibles del abdomen, se identifica hígado cirrótico. Lesiones focales hipovasculares hepáticas de aspecto quístico de 9 y 8 mm en segmento III y V respectivamente. Circulación colateral esplenorrenal, varices periesofágicas y perigástricas. Colelitiasis. Bazo aumentado tamaño, mide 146 mm de eje cefalocaudal. Nefrolitiasis derecha de 2 mm, no obstructiva. Moderada ascitis.
Impresión: Ateromatosis calcificada aórtica y de vasos coronarios. Cirrosis hepática con signos de hipertensión portal. Colelitiasis. Nefrolitiasis derecha, no obstructiva.